TC DE TÓRAX

HALLAZGOS:
Árbol traqueo-bronquial principal permeable. Áreas parcheadas difusas de vidrio esmerilado de predominio periférico y basal, algunas de ellas condensantes, mayor hacia las bases. Atelectasias subsegmentaria en ambos lóbulos inferiores. No se identifican nódulos sospechosos. Superficies pleurales y pericardio sin alteraciones. Corazón de tamaño normal. Grandes vasos mediastínicos de trayecto y calibre normales. Adenopatías paratraqueales izquierdas de hasta 10 mm. Esqueleto torácico sin lesiones de aspecto agresivo. En las porciones visibles del abdomen se identifica lesión quística hepática del segmento II-III, de hasta 40 mm.

IMPRESIÓN:
Focos de aumento de la densidad con distribución de neumonía organizada, hallazgo considerado típico para neumonía COVID19. Adenopatías mediastínicas inespecíficas. Quiste hepático simple.